Informe de TC de tórax
Descripción de hallazgos: Árbol tráqueo-bronquial principal permeable. Grandes vasos mediastínicos de calibre normal. Ateromatosis cálcica de aorta, ramas principales y arterias coronarias. Opacidades en vidrio esmerilado y patrón reticular de predominio peribroncovascular difuso con respeto de las bases asociado a bronquiectasias por tracción de predominio central, sin variaciones significativas. Bula subpleural segmento posterior de lóbulo inferior derecho, sin cambios con respecto a estudio anterior. Numerosos nodulos sólidos intraparenquimatosos sin cambios significativos con respecto a estudio previo. Linfonodos paraórticos y paratraqueales sin variaciones. Linfonodo hiliar derecho de 12mm. No se observa derrame pleural. Corazón aumentado de tamaño. Lesión quística de 32 x 36mm con contenido liquido en relación a articulación acromioclavicular derecha. En cortes abdominales se observa nódulo de 16 mm de diámetro en el lóbulo hepático izquierdo, que realza en forma homogénea con el medio de contraste.
Impresión: Control de enfermedad pulmonar difusa con signos de fibrosis, sin cambios significativos. Nódulos pulmonares sólidos sin cambios significativos. }Ateromatosis cálcica de aorta, vasos supraórticos y coronarias. Nódulo hepático hipervascularizado que podría corresponder a implante secundario. Se sugiere estudio dirigido. Masa quística en relación a articulación acromioclavicular.